INFORME DE TC DE TÓRAX
HALLAZGOS: Vía aérea principal permeable. Traqueostomía bien posicionada. No se observa focos de condensación. Moderado derrame pleural derecho, sin signos de loculación y leve derrame pleural izquierdo. Atelectasia parcial del lóbulo inferior derecho. No se observa nódulos de carácter sospechoso. Grandes vasos mediastínicos permeables. El tronco arterial pulmonar mide 32 mm. Corazón de tamaño normal, no se observa derrame pericárdico. Aorta torácica permeable y de calibre normal, con algunas calcificaciones parietales. Linfonodos paracardíacos derechos de hasta 8 mm. No se identificaron otras adenopatías mediastínicas. Pequeños nódulos hipodensos tiroideos bilaterales. Catéteres centrales de inserción periférica bilaterales con extremos el derecho en la unión cavo atrial y el izquierdo en vena cava superior. Sonda enteral avanzada a abdomen. Sin lesiones óseas de carácter agresivo. Ascenso de la cúpula frénica derecha. Moderada ascitis y leve neumoperitoneo.
IMPRESIÓN: Moderado derrame pleural derecho y leve a izquierda. Dilatación de la arteria pulmonar. Adenopatías paracardíacas derechas. Pequeños nódulos tiroideos. Ateromatosis aórtica.